Informe de TC de tórax
Descripción de hallazgos: Artefacto por movimiento respiratorio, que degrada la calidad estudio. Árbol traqueo-bronquial principal permeable. Bronquiectasias cilíndricas en lóbulo medio. Algunas opacidades reticulares y en banda en los segmentos basales de los lóbulos inferiores, con tenue vidrio esmerilado a izquierda y bronquiectasias a derecha, que persisten en las adquisiciones en prono. Nódulo pericisural izquierdo completamente calcificado (imagen 191) y nódulo calcificado en segmento basal posterior del lóbulo inferior izquierdo, benignos. No se observa nódulos pulmonares de aspecto sospechoso. Tenue vidrio esmerilado peribroncovascular en el lóbulo superior derecho, que puede ser inflamatorio. No se observa derrame pleural. Pericardio sin alteraciones. Corazón de tamaño normal. Calcificaciones en arterias coronarias. Ateromatosis cálcica aortica y de vasos supraaórticos. No se visualiza la vena yugular interna derecha. No se observa linfonodos mediastínicos aumentados de tamaño, se identifican algunos calcificados. Esqueleto torácico sin lesiones traumáticas ni infiltrativas. Varices periesofágicas.
Impresión diagnóstica: Examen sin evidencias de diseminación torácica secundaria. Bronquiectasias derechas y mínimos cambios fibróticos pulmonares bibasales. Ateromatosis aortica y coronaria.